TC DE TÓRAX

HALLAZGOS:
Lobectomía superior derecha. Tráquea permeable, levemente desplazada a derecha. Discreta distorsión y disminución de calibre de los bronquios del lóbulo medio e inferior derecho. Cavitaciones y bronquiectasias quísticas agrupadas en segmento apicoposterior del LSI. Una de estas presenta contenido en su interior y sus paredes se observan engrosadas, lo que puede traducir sobreinfección o colonización por hongos. Bronquiectasias en el segmento superior del lóbulo inferior derecho. Las bronquiectasias en ambas localizaciones se asocian a focos densos periféricos con calcificaciones en su interior, compatible con áreas de fibrosis. Nódulos centrolobulillares en vidrio esmerilado en la periferia del segmento superior del LID sugerentes de compromiso inflamatorio de la vía aérea pequeña. Pequeño nódulos calcificados en lóbulo medio y LSI, de aspecto benigno. No se observa derrame pleural. Grandes vasos de calibre conservado. Calcificaciones parietales aorticas. Corazón de tamaño normal. No se observan linfonodos mediastínicos aumentados de tamaño. Calcificación pleural posterior en el tercio superior del hemitórax derecho.

IMPRESIÓN:
Lobectomía superior derecha. Lesiones cicatriciales y bronquiectasias en las localizaciones descritas, una de ellas en el lóbulo superior izquierdo con imagen sospechosa de infección o colonización por hongos. Densidades centrolobulillares agrupadas en el lóbulo inferior derecho que pueden traducir compromiso inflamatorio en relación a la vía aérea pequeña.